Informe de TC de tórax
Descripción de hallazgos: Examen técnicamente adecuado con buena opacificación del tronco arterial pulmonar y sus ramas. No se identifican defectos de lleno luminales de árbol arterial pulmonar compatibles con trombos. El tronco de la arteria pulmonar mide 24 mm. Cavidades cardíacas de tamaño conservado, con relación VD/VI menor a 1. Ateromatosis aorto coronarias. Pleura y pericardio sin alteraciones. No se identifican linfonodos mediastínicos ni hiliares aumentados de tamaño. Pequeños linfonodos paratraqueal izquierdo bajo y subcarinal calcificados, inespecíficos. No se observan focos de condensación pulmonar ni nódulos pulmonares mayores de 5 mm. Opacidades intersticiales lineales subpleurales basales derechas, posiblemente hipoventilatorias. No se observan lesiones óseas traumáticas ni de aspecto agresivo. Lesión calcificada de 30 mm adyacente al lóbulo tiroideo izquierdo, secuelar.
Impresión: Examen sin evidencia de tromboembolismo pulmonar.